DESCRIPCIÓN DE HALLAZGOS: Árbol traqueo-bronquial principal permeable. No han aparecido imágenes de condensación ni nódulos. No hay derrame pleural ni pericárdico. Corazón de tamaño normal. Grandes vasos mediastínicos de trayecto y calibre normales. No se observan linfonodos mediastínicos aumentados de tamaño. Esqueleto torácico sin lesiones de aspecto agresivo.
IMPRESIÓN: Examen sin evidencia de diseminación torácica de primario conocido.